Hallazgos: Examen técnicamente adecuado, con buena opacificación del tronco arterial pulmonar y sus ramas. No se identifican defectos de llene en el árbol arterial pulmonar sugerentes de trombos. El tronco de la arteria pulmonar mide 28 mm. Corazón de tamaño normal con relación VD / VI < 1. Pericardio fino. Superficie pleural sin alteraciones. Grandes vasos mediastínicos de trayecto y calibre normal. No se identifican linfonodos mediastínicos ni hiliares aumentados de tamaño. Tráquea y bronquios principales permeables. Leve engrosamiento bronquial bilateral y algunas impactaciones mucosas en ambos bronquios principales. No se observan focos de condensación pulmonar. Tampoco nódulos sospechosos. Tenues opacidades centrolobulillares en vidrio esmerilado en ambos lóbulos superiores. Opacidades subpleurales bibasales, de aspecto hipoventilatorio.
Impresión: Examen sin evidencia de tromboembolismo pulmonar. Leve engrosamiento bronquial bilateral de aspecto inflamatorio asociado a algunos signos de bronquiolitis respiratoria.